Informe de TC de tórax

Descripción de hallazgos:
Tráquea permeable, con algunas secreciones. Oclusión completa por secreciones del bronquio intermedio, con extensión a los bronquios segmentarios y subsegmentarios de lóbulo medio y lóbulo inferior derecho. Tubo traqueal a 37 mm de la carina. Atelectasia completa del lóbulo medio. Bandas atelectásicas basales izquierdas. No se observa condensaciones ni nódulos sospechosos. Grandes vasos mediastínicos de calibre conservado. Placas de ateroma calcificadas parietales aórticas. Corazón de tamaño conservado. Extensas calcificaciones coronarias. No se observa derrame pericárdico. No se identifica adenopatías. No se observa lesiones óseas destructivas. Cisura accesoria en el lóbulo inferior derecho, como variante anatómica.

Impresión:
Atelectasia del lóbulo medio, con signos de obstrucción por secreciones del bronquio intermedio. Ateromatosis aortocoronaria.